Hallazgos:
Árbol tráqueo-bronquial principal permeable. Grandes vasos mediastínicos de trayecto y calibre normales. El tronco de la arteria pulmonar mide 22mm. Pulmones bien insuflados, sin imágenes de condensación, con pequeñas bandas atelectásicas subsegmentarias bibasales. Superficies pleurales y pericardio sin alteraciones. Corazón de tamaño normal. No se observan linfonodos mediastínicos aumentados de tamaño. Esqueleto torácico sin lesiones.

Impresión:
Pequeñas bandas atelectásicas bibasales. Resto de examen sin hallazgos de significado patológico.